Hallazgos: Se obtiene adecuada opacificación de la arteria pulmonar y de sus ramas principales, identificando defectos de llene central en ramas subsegmentarias anteriores del lóbulo superior derecho, a nivel de la bifurcación de las ramas para los segmentos medial y lateral de lóbulo medio, y en segmentos basales anterior y posterior del lóbulo inferior derecho. Corazón de tamaño normal, con adecuada relación de las cámaras ventriculares. Relación VD / VI menor de 1. Calcificaciones coronarias en DA. Tronco de la arteria pulmonar de 25 mm, de calibre normal. Vía venosa yugular derecha con extremo distal en aurícula derecha y vía venosa central izquierda con extremo en vena cava superior. Tubo traqueal a 19mm de la carina, en posición baja. Tráquea y bronquios principales permeables. Aumento de densidad de las opacidades parenquimatosas pulmonares bilaterales, de predominio periférico posterior y hacia bases pulmonares, conservando similar distribución. En este control la mayoría de las áreas de opacidad en vidrio esmerilado visualizadas en estudio previo, actualmente se corresponden con áreas de relleno alveolar y focos de condensación más acentuados hacia la periferia y bases. Se han hecho evidente, el engrosamiento de los septos particularmente en algunas áreas asociadas a vidrio esmerilado persistente, y bandas parenquimatosas periféricas paralelas a la superficie pleural que determinan leve retracción. También han aparecido algunas dilataciones bronquiales focales, más evidentes en el segmento anterior de lóbulo superior derecho y en lóbulo medio. No se identifica derrame pleural ni pericárdico. Escasas calcificaciones parietales en arco aórtico. Adenopatía subcarinal sin cambios. No se identifican lesiones óseas traumáticas ni destructivas en esqueleto torácico.
Impresión: Tromboembolismo pulmonar agudo de ramas segmentarias y subsegmentarias derechas, sin signos de sobrecarga ventricular derecha. Aumento de densidad y similar distribución de las opacidades pulmonares bilaterales, predominando actualmente las imágenes de condensación y de relleno alveolar por sobre el vidrio esmerilado. Se han hecho evidentes el engrosamiento de los septos, dilataciones bronquiales aisladas y bandas parenquimatosas subpleurales levemente retráctiles. Ateromatosis aortocoronaria.